Tomografía computada de tórax

Descripción de hallazgos:
Traquea y vía aérea central permeables. Escasas opacidades pulmonares, de distribución peribronquial, sin constituir áreas de consolidación. No se ven lesiones pulmonares cavitadas. En el mediastino no hay masas ni adenopatías, el corazón y los grandes vasos presentan calibre y trayecto normal, la arteria pulmonar tiene un diámetro transverso aproximado de 29 mm. No hay derrame pleural ni pericárdico. Las imágenes abdominales muestran litiasis renal izquierda de aspecto no obstructiva.

Impresión:
Escasas opacidades pulmonares parenquimatosas peribronquiales en lóbulos inferiores, probablemente de etiología infecciosa aunque no específicas.